Tomografía computada de tórax
Hallazgos: Se obtiene una adecuada opacificación de la arteria pulmonar y sus ramas, no se observan imágenes endoluminales sugerentes de trombos. Tronco de arteria pulmonar de calibre normal Árbol tráqueo-bronquial principal permeable. Grandes vasos mediastínicos de trayecto y calibre normal. Pulmones bien insuflados, sin imágenes de condensación. Banda atelectásica lineal en el segmento medial del lóbulo medio. No se observa derrame pleural. No se observa linfonodos mediastínicos aumentados de tamaño. Corazón de tamaño normal. No se observa derrame pericárdico.
Impresión: Examen negativo para tromboembolismo pulmonar.